Descripción de hallazgos:
Traquea y bronquios permeables y de calibre normal. En el parénquima pulmonar no se observan nódulos ni focos de condensación. Superficies pleurales normales, sin derrame. Grandes vasos de configuración y calibre conservado. Corazón de tamaño normal. No se observan linfonodos hiliares o mediastínicos aumentados de tamaño. Catéter de quimioterapia con extremo en vena cava superior.

Impresión diagnóstica:
Examen sin hallazgos sugerentes de diseminación secundaria intratorácica.